TOMOGRAFÍA COMPUTADA DE TÓRAX
DESCRIPCIÓN DE HALLAZGOS: Árbol traqueobronquial principal permeable. Parénquima pulmonar sin imágenes de condensación ni nódulos sospechosos. Fina banda atelectásica subsegmentaria del segmento inferior de la língula. Superficies pleurales y pericardio sin alteraciones. Corazón de tamaño normal. No hay derrame ni engrosamiento pleural o pericárdico. Grandes vasos mediastínicos de trayecto y calibre normales. La adenopatía paratraqueal inferior izquierda, ha aumentado de tamaño desde 19 a 24 mm medido en su eje corto (imagen 123). No observo otras adenopatías hiliares ni mediastínicas. Catéter venoso derecho con extremo a nivel de vena cava superior. No se aprecia lesiones óseas traumáticas ni destructivas.
IMPRESIÓN DIAGNÓSTICA: Aumento de tamaño de la adenopatía mediastínica.